INFORME DE TC DE TÓRAX

DESCRIPCIÓN DE HALLAZGOS:
Tráquea y bronquios principales permeables. No se han agregado nuevos focos de condensación. Resolución de algunas opacidades nodulares centrolobulillares de los segmentos basales posterior y lateral del lóbulo inferior izquierdo, persistiendo algunas opacidades en vidrio esmerilado. Los restantes nódulos periféricos bilaterales, no presentan cambios significativos. Resolución de las atelectasias bibasales, persistiendo escasas bandas en base izquierda. Bandas parenquimatosas apicales bilaterales sin cambios. En control actual no se observa derrame pleural. Ya no es evidente la colección en relación articulación esternoclavicular derecha, identificando sólo aumento densidad de las partes blandas adyacentes y de menor extensión con respecto estudio previo. Se ha retirado el drenaje subcutáneo de la región supraesternal. Tampoco se define la colección líquida extrapleural apical derecha. Linfonodos mediastínicos menores de 10 mm. Persisten las adenopatías hiliares derechas, sin cambios significativos. Grandes vasos mediastínicos de calibre y trayecto normal. Resto del estudio de sin cambios significativos.

IMPRESIÓN:
Significativa resolución de la colección esternoclavicular derecha que se controla, persistiendo algunos cambios de aspecto inflamatorio de los tejidos blandos adyacentes. Ya no se observa la colección apical derecha ni derrame pleural. Disminución de los focos de bronquiolitis infecciosa en lóbulo inferior izquierdo. Resto sin cambios significativos.